Tomografía computada de tórax

Descripción de hallazgos:
Tráquea y bronquios principales permeables. No se observa imagen de condensación. Nódulo de 2 mm (imagen 107) en el segmento anterior del lóbulo superior derecho, no se observa nódulos mayores de 5 mm. Enfisema centrolobulillar aislado e imágenes quísticas en base derecha. Engrosamiento septal y retículo subpleural bilateral de predominio basal, con aisladas bronquiolectasias por tracción y tenue vidrio esmerilado. No se observa panalización. Superficies pleurales y pericardio sin alteraciones. Corazón de tamaño aumentado, por crecimiento de las aurículas. Grandes vasos mediastínicos de trayecto y calibre normales. Ateromatosis calcificada aórtica y en el trayecto de las arterias coronarias. No se identifica linfonodos mediastínicos aumentado de tamaño. Esqueleto torácico sin lesiones traumáticas ni de aspecto agresivo. Marcapasos en región infraclavicular izquierda, con cables continuos y electrodos en aurícula derecha y ventrículo derecho.

Impresión diagnóstica:
Signos de enfermedad pulmonar intersticial, con algunos elementos de fibrosis. Ateromatosis aórtica coronaria. Cardiomegalia.